Hallazgos:
Árbol traqueobronquial principal permeable. No se observan nódulos pulmonares de aspecto sospechoso. Pequeña opacidad nodular adyacente a la cisura mayor derecha, con aspecto de linfonodo intrapulmonar (imagen 144). Pequeñas opacidades en vidrio esmerilado peribroncovasculares en el segmento posterior del lóbulo superior derecho. Atelectasias subsegmentarias basales derechas. Pleura y pericardio sin alteraciones. Grandes vasos mediastínicos de calibre normal. Placas finas parietales calcificadas aórticas. No se observan linfonodos mediastínicos aumentados de tamaño. Imágenes escleróticas de hasta 7 mm en el aspecto posterior del sexto arco costal izquierdo y en algunos arcos costales anteriores derechos, que posiblemente correspondan a focos enostosis. Fracturas antiguas del 3°, 4° y 5° arcos costales izquierdos y del 8° derecho. Nódulo tiroideo izquierdo hipodenso de 6 mm.

Impresión diagnóstica:
Estudio sin evidencia de diseminación torácica de primario conocido. Pequeñas opacidades en vidrio esmerilado en lóbulo superior derecho, que impresionan de origen inflamatorio infeccioso. Controlar de estimarse necesario. Nódulo tiroideo izquierdo. Ateromatosis aórtica.